TC DE TÓRAX
HALLAZGOS: Leve disminución de calibre de la tráquea subglótica en una longitud de aproximadamente 15 mm, la cual mide hasta 10 mm de diámetro en sentido antero-posterior; en este segmento, la tráquea es de superficie irregular, sin engrosamiento parietal ni úlceras. La superficie mucosa subglótica es discretamente irregular en su porción anterior. El árbol tráqueo-bronquial intratorácico no presenta alteraciones. Pulmones adecuadamente insuflados. No se observa condensaciones ni nódulos mayores de 4 mm. No se observa derrame pleural ni neumotórax. Corazón de tamaño normal. Grandes vasos mediastínicos de trayecto y calibre normales. No se observa linfonodos mediastínicos aumentados de tamaño. Escaso tejido tímico en el mediastino anterior. Esqueleto torácico sin lesiones traumáticas ni infiltrativas evidentes.
IMPRESIÓN: Leve disminución de calibre de la tráquea subglótica de aspecto secuelar, sin signos inflamatorios actuales.